TOMOGRAFÍA COMPUTADA DE TÓRAX

HALLAZGOS:
Examen limitado por artefacto de movimiento. Árbol traqueo-bronquial principal permeable. Pulmones adecuadamente insuflados, sin imágenes de condensación. Bandas atelectasicas subsegmentarias bibasales. Pequeño nódulo calcificado de 2 mm paracisural izquierdo. Superficies pleurales y pericardio sin alteraciones. Corazón de tamaño normal. Leve cantidad de líquido pericárdico. Grandes vasos mediastínicos de trayecto y calibre normales. El tronco de la arteria pulmonar mide 25mm No se observan linfonodos mediastínicos aumentados de tamaño. Esqueleto torácico sin lesiones.

IMPRESIÓN DIAGNÓSTICA:
Examen sin hallazgos significativos.